TC DE TÓRAX

DESCRIPCIÓN DE HALLAZGOS:
Árbol traqueo-bronquial principal permeable. Sin imágenes de condensación ni nódulos pulmonares mayores de 5 mm. Persiste pequeña banda atelectásica subsegmentaria basal anteromedial del LII. Superficies pleurales y pericardio sin alteraciones. Corazón de tamaño normal. Grandes vasos mediastínicos de trayecto y calibre normales. El tronco de la arteria pulmonar mide 27 mm. No se observa linfonodos mediastínicos aumentados de tamaño. Esqueleto torácico sin lesiones de carácter agresivo. Reservorio de quimioterapia sobre hemitórax derecho con extremo distal en vena cava superior.

IMPRESIÓN:
Examen sin evidencia de diseminación torácica.